HALLAZGOS: Tubo endotraqueal en posición adecuada con su extremo aproximadamente a 2.8 cm. de la carina. El árbol tráqueo bronquial principal se observa permeable. Foco de condensación en segmentos basales posteriores y laterales de ambos lóbulos inferiores. No se observa derrame pleuraL. El tronco de la arteria pulmonar se observa discretamente dilatado. No se observa linfonodos mediastínicos aumentados de tamaño.